Antecedentes: 9º día post operatorio timectomía. Obs colección pericardiaca.
Hallazgos: Cambios post quirúrgicos en mediastino anterior, con escasa cantidad de líquido por delante de la aorta ascendente, sin evidencias de una colección. Neumotórax izquierdo de moderada cuantía. Derrame pleural izquierdo leve. Atelectasia y condensación global del lóbulo inferior izquierdo. Bandas atelectásicas en el lóbulo inferior derecho. Pequeños focos de condensación y atenuación en vidrio esmerilado en el lóbulo superior derecho, posiblemente de origen inflamatorio. Grandes vasos mediastínicos de trayecto y calibre normales. Corazón aumentado de tamaño, por dilatación de las aurículas y del VI. Válvula aórtica protésica. No se observa derrame pericárdico . Dispositivo marcapasos en VD.